Informe de TC de tórax

Hallazgos:
Árbol traqueo-bronquial principal permeable. Tubo traqueal a 1.5 cm de la carina. Pulmones hipoinsuflados. Atelectasia parcial pasiva del LII y atelectasias subsegmentarias en la língula. Derrame pleural bilateral laminar, mayor a izquierda. No se observan nódulos sospechosos. Superficies pleurales y pericardio sin alteraciones. Corazón de tamaño en el límite superior normal. El tronco de la arteria pulmonar mide hasta 30 mm. Grandes vasos mediastínicos de trayecto normal. Vía venosa subclavia izquierda y vía venosa yugular derecha con extremo distal en vena cava superior. No se observan linfonodos mediastínicos aumentados de tamaño. Sonda enteral con extremo distal en estómago. En imágenes del abdomen superior se observan pequeñas lesiones hipovasculares en hígado y bazo descritas en tomografía de abdomen del 29.11.15. Leve cantidad de líquido perihepático y periesplénico. Elementos de artrodesis y de vertebroplastía en vertebras dorsales bajas asociado a leve enfisema de partes blandas adyacentes. Secuelas de fracturas de los arcos anteriores de T5, T6 Y T7 izquierdos.

Impresión diagnóstica:
Atelectasia parcial pasiva del LII y subsegmentarias de la língula. Derrame pleural laminar bilateral, mayor izquierda. Tubo traqueal en posición baja.